TC de tórax
Hallazgos: Examen técnicamente adecuado, con buena opacificación de la arteria pulmonar y sus ramas. No se observan defectos de llene en el árbol arterial pulmonar compatibles con trombos. Tronco de la arteria pulmonar mide 24 mm. Cámaras cardíacas de tamaño conservado, con relación VD-VI menor a 1 . Restantes vasos mediastínicos sin alteraciones. No se observa linfonodos mediastínicos aumentados de tamaño. Superficies pleurales y pericardio sin alteraciones. Árbol tráqueo-bronquial principal permeable. Opacidades reticulares basales y periféricas en el segmento basal posterior del lóbulo inferior izquierdo, con bronquiectasias por tracción y algunas imágenes cistoídeas, compatible con foco de fibrosis focal, sin cambios. No se observan imágenes de condensación. Prácticamente ha desaparecido el nódulo previamente descrito en el segmento basal medial del LID. Imagen lineal subpleural en el segmento basal anterior del lóbulo inferior derecho, de aspecto cicatricial. Esqueleto torácico sin lesiones traum áticas ni destructivas evidentes.
Impresión diagnóstica: Examen sin evidencias de tromboembolismo pulmonar.